TC de tórax
Descripción de hallazgos: Árbol traqueo-bronquial principal permeable. Pulmones sin imágenes de condensación. Nódulo subpleural en el segmento posterior del LII (imagen 202) y pequeño nódulo de 2 mm del segmento basal posterior del lóbulo inferior derecho (imagen 182), sin cambios. No se identifica otros nódulos mayores de 3 mm. Superficies pleurales sin alteraciones. No se observa derrame pericárdico. Corazón de tamaño normal. Grandes vasos mediastínicos de trayecto y calibre normales. Tronco de la arteria pulmonar de 27 mm. Lesión mediastínica anterior de aspecto quístico, de bordes bien delimitados, con densidad líquida homogénea y sin realce con el uso de contraste, de discreto mayor tamaño respecto estudio previo. Mide 31 mm en su eje axial máximo (antes 28 mm). No se observan linfonodos mediastínicos aumentados de tamaño. Esqueleto torácico sin lesiones de aspecto destructivo ni infiltrativo evidentes. Cambios degenerativos en columna dorsal. Nódulo suprarrenal izquierdo (50 UH) de naturaleza indeterminada, sin cambios. Nódulo tiroideo izquierdo sin cambios.
Impresión diagnóstica: Estudio torácico sin evidencia de enfermedad pulmonar intersticial. Lesión quística en mediastino anterior de aspecto no agresivo de discreto mayor tamaño. Pequeños nódulos pulmonares benignos (estables desde mayo de 2016) Nódulo suprarrenal izquierdo, indeterminado, sin cambios. Nódulo tiroideo izquierdo.